TC de tórax
Descripción de hallazgos: Artefacto de movimiento respiratorio lo que deteriora a calidad de la imagen. En éstas condiciones: Tráquea y bronquios principales permeables. Secreciones mucosas en la tráquea y bronquios fuentes. Opacidades de relleno alveolar en segmentos basales de ambos lóbulos con tenues imágenes de broncograma aéreo a izquierda y vidrio esmerilado que pudieran estar en contexto de focos de condensación. Mínimo derrame pleural bilateral y atelectasias subsegmentarias bibasales. Corazón aumentado de tamaño a expensas de las cámaras izquierdas, sin signos de sobrecarga ventricular derecha. Aorta permeable de calibre conservado. Ateromatosis cálcica en troncos supra aórticos, aorta y arterias coronarias. Tronco de la arteria pulmonar mide 32 mm, destaca el aumento de calibre de arterias segmentarias y subsegmentarias bilaterales. No se observan linfonodos mediastínicos aumentados de tamaño. Esqueleto torácico sin evidentes lesiones de aspecto infiltrativo. Severos cambios degenerativos multisegmentarios. Hipercifosis dorsal.
Impresión diagnóstica: Opacidades de relleno alveolar en segmentos basales bilaterales algo más acentuadas a izquierda que pudieran corresponder a focos de condensación, asocian atelectasias subsegmentarias bibasales y mínimo derrame pleural. Cardiomegalia global, sin signos de sobrecarga ventricular derecha. Signos de hipertensión pulmonar. Ateromatosis cálcica de troncos supraaórticos, aorta y arterias coronarias.